Informe de TC de tórax
Hallazgos: Vía aérea principal permeable. Traqueocele derecho. Engrosamiento bronquial. Bronquiectasias varicosas y quísticas bilaterales, de predominio en lóbulos inferiores, lóbulo medio y língula, con mayor compromiso del LII, con escaso contenido. Enfisema centrolobulillar y en menor medida paraseptal, bilateral leve. No se observa condensaciones, nódulos sospechosos ni derrame pleural. No hay signos de enfermedad intersticial. Grandes vasos mediastínicos de trayecto y calibre conservado. Corazón de tamaño normal. No se observan linfonodos mediastínicos mayores de 10 mm. No se observa lesiones óseas traumáticas ni destructivas en el esqueleto torácico. Hernia hiatal por deslizamiento. Pequeñas hernias diafragmáticas posteriores, con contenido adiposo.
Impresión: Extensas bronquiectasias bilaterales. Enfisema pulmonar leve. Hernia hiatal.